TC de tórax
Hallazgos: Árbol traqueo bronquial principal permeable. Pulmones sin imágenes de condensación. No se observan nódulos pulmonares de aspecto sospechoso. No se observa derrame pleural. Superficie pleural y pericardio sin lesiones. Corazón de tamaño normal. Grandes vasos mediastínicos son de calibre y trayecto conservado. Linfonodos mediastínicos de tamaño normal. No se observan lesiones traumáticas ni infiltrativas en esqueleto torácico.
Impresión: Examen sin hallazgos sugerentes de diseminación en el tórax